TC de tórax
Hallazgos: Árbol traqueo-bronquial principal permeable. Enfermedad pulmonar caracterizada por reticulo intralobulillar de distribución peribroncovascular y periférica, asociada a signos de fibrosis (bronquiolectasias por tracción y disminución de volumen), y patron de atenuación en mosaico, de predominio en LM y LSD. No se aprecia gradiente apicobasal ni panalización. Superficies pleurales y pericardio sin alteraciones. Corazón de tamaño normal. Grandes vasos mediastínicos de trayecto y calibre normales. Tronco de la arteria pulmonar de calibre aumentado, mide 35 mm. Leve ateromatosis aortica. Adenopatía paratraqueal inferior derecha de 11 mm de diámetro menor. Linfonodo subaórtico de 9 mm. No se observa adenopatías hiliares. Pequeña hernia hiatal. Disminución difusa de la densidad hepática.
Impresión diagnóstica: Enfermedad pulmonar fibrosante, estable con respecto a examen previo. Considerar Neumonitis por hipersensibilidad o enfermedad asociada a enfermedad del tejido conectivo. Dilatación del tronco de la arteria pulmonar. Puede corresponder a hipertensión arterial pulmonar. Esteatosis hepática difusa.